TC de tórax

Hallazgos:
Se logra adecuado contraste en la arteria pulmonar y ramas segmentarias. No se observa defectos de llene sugerentes de trombos. Grandes vasos mediastínicos de trayecto y calibre normal. El tronco de la arteria pulmonar mide 21 mm. Placas de ateroma mixtas en la aorta torácica. Cámaras cardiacas de tamaño normal, sin desviación de septo y con relación VD/VI menor a 1. Tenues calcificaciones del plano valvular aórtico. Ateromatosis coronaria. No se observa derrame pleural. Artefacto de movimineto respiratorio, principalmente en las bases, que limita su evaluación. Árbol tráqueo-bronquial principal permeable. Leve engrosamiento de las paredes bronquiales. Pulmones hipoinsuflados, sin imágenes de condensación ni nódulos mayores a 4 mm. Atelectasias subsegmentarias en lóbulo medio y especialmente en lóbulos inferiores. Fenómenos hipoventilatorios en porciones declives. No se observa linfonodos mediastínicos aumentados de tamaño. Linfonodos calcificados hiliar derecho y subcarinal, inespecíficos.

Impresión:
Examen sin evidencias de tromboembolismo pulmonar. Ateromatosis aorto-coronaria. Calcificaciones del plano valvular aórtico.